TOMOGRAFÍA COMPUTADA DE TÓRAX

DESCRIPCIÓN DE HALLAZGOS:
Vía aérea principal permeable. No se observan imágenes de condensación. Persiste nódulo de 4 mm en el segmento apical del lóbulo superior derecho y nódulo de 3 mm paracisural derecho, sin variaciones de tamaño respecto a examen previo. No se observa derrame pleural ni neumotórax. Grandes vasos mediastínicos de trayecto y calibre conservados. Corazón de tamaño normal. Calcificaciones en arterias coronarias. Linfonodos mediastínicos de tamaño normal.

IMPRESIÓN:
Pequeños nódulos pulmonares derechos estables en tamaño. Ateromatosis cálcica de arterias coronarias.